Hallazgos:
Examen pulmonar con artefacto de movimiento de la paciente. Tráquea permeable. Ocupación por contenido hipodenso del bronquio intermedio. Opacidades nodulares y de relleno alveolar mal definidas en los lóbulos superiores y el lóbulo inferior derecho. Condensación y atelectasia de lóbulo medio y lóbulo inferior y de los segmentos basales del lóbulo inferior izquierdo. Leve derrame pleural derecho y laminar izquierdo. No se observa derrame pericárdico. Corazón con leve crecimiento de la aurícula izquierda. Ateromatosis cálcica de arterias coronarias. Grandes vasos mediastínicos de calibre y trayecto normales. Ateromatosis cálcica la raíz aórtica, arco aórtico, aorta descendente y vasos supraaórticos. Adenopatía paraesofágica izquierda de 11 mm. Lesión nodular retrocrural izquierda, de bordes bien definidos, homogénea, de densidad líquida, que mide 36 x 48 mm. Esqueleto torácico sin lesiones traumáticas ni destructivas. Tiroides aumentada de tamaño, de densidad heterogénea. Sonda enteral con extremo distal en estómago. Sobredistensión vesicular.

Impresión:
Condensación y atelectasia de lóbulo medio y lóbulo inferior derecho, con signos de obstrucción del bronquio intermedio por secreciones. Considerar aspiración. Focos de relleno alveolar en lóbulo inferior izquierdo y lóbulos superiores, de aspecto inflamatorio - infeccioso. Leve derrame pleural derecho y laminar izquierdo. Lesión de aspecto quístico retrocrural izquierda, que podría corresponder a un linfangioma. Ateromatosis aorto- coronaria. Bocio.